Hallazgos:
Tráquea y bronquios principales permeables. No se identifican focos de condensación ni nódulos sospechosos. Nódulos de hasta 3 mm subpleurales, algunos calcificados, de aspecto benigno. No se identifica derrame pleural ni pericárdico. Corazón de tamaño conservado. Dilatación aneurismática de hasta 42 mm de la aorta ascendente. Tronco pulmonar de diámetro conservado. Adenopatía del ligamento pulmonar derecho de 10 mm en el eje corto. No se observa otras adenopatías mediastínicas, hiliares ni axilares. No se identifica lesiones óseas traumáticas ni infiltrativas.

Impresión:
Dilatación de aorta ascendente. Adenopatía mediastínica derecha.